TOMOGRAFÍA COMPUTADA DE TÓRAX
DESCRIPCIÓN DE HALLAZGOS: El territorio vascular pulmonar no se observa defecto de llene que sugieren tromboembolismo. El tronco de la arteria pulmonar principal mide 27 mm. Corazón gradualmente aumentado de tamaño. Aorta de calibre normal. Ateroesclerosis aórtica. Leve derrame pleural bilateral. Enfisema pulmonar centrolobulillar y paraseptal. Condensación y disminución de volumen en lóbulos inferiores. A derecha de contornos mal definidos. Tubo de drenaje pleural con extremo en el ápice del hemitórax derecho. No se observa neumotórax.
IMPRESIÓN: Sin evidencias de tromboembolismo pulmonar. Enfisema pulmonar. Hallazgos de congestión vascular pulmonar. Leve derrame pleural bilateral. Condensación y disminución de volumen en ambos lóbulos inferiores.